Tomografía computada de tórax
Descripción de hallazgos: Árbol traqueo-bronquial principal permeable. No se observa focos de condensación. Nódulo de 3 mm de segmento apical del lóbulo superior derecho (imagen 85), sin cambios respecto a estudio anterior. No han aparecido nuevos nódulos. No se identifica engrosamiento ni derrame pleural. Tampoco hay neumotórax. Corazón de tamaño normal. No se observa engrosamiento ni derrame pericárdico. No hay representación de la vena subclavia izquierda y hay desarrollo algunas colaterales en la pared torácica superior. Restantes vasos mediastínicos de trayecto y calibre conservados. La adenopatía subcarinal ha aumentado de tamaño, mide actualmente 24 mm de diámetro menor. Han aparecido adenopatías paraaórticas, paratraqueales superiores, cervicales y en cadena mamaria interna a izquierda, periesofágicas y retrocrurales derechas de hasta 17 mm. Catéter de reservorio pectoral izquierdo con extremo distal en vena cava superior. Secuelas de fracturas costales izquierdas, sin cambios. No se identifica lesiones óseas destructivas en el esqueleto torácico. Deformidad de la cabeza humeral izquierda. Atrofia de la musculatura de la cintura escapular izquierda.
Impresión: Mayor número y tamaño de adenopatías mediastínicas bilaterales y cervicales inferiores izquierdas, de aspecto metastásico. Pequeño nódulo pulmonar derecho, sin cambios. Signos de trombosis venosa crónica subclavia izquierda.